Informe de TC de tórax

Hallazgos:
Vía aérea principal permeable. Tubo traqueal a 42 mm de la carina. Atelectasia de casi la totalidad de los lóbulos inferiores. Colección líquida parcialemente delimitada en los segmentos apical y posterior del lóbulo superior derecho, de aproximadamente 70 x 43 x 57 mm. Leve engrosamiento septal y opacidades en vidrio esmerilado del lóbulo superior derecho. Burbujas de gas y leve cantidad de líquido en el espacio pleural derecho. Tubo pleural derecho con extremo distal en la región apical del espacio pleural. Grandes vasos mediastínicos de calibre conservado. Catéter yugular derecho con extremo distal en vena cava superior. Corazón de tamaño normal. No se observa derrame pericárdico. Linfonodos mediastínicos paratraqueales superiores derechos de hasta 10 mm. Sonda enteral avanzada a abdomen. Leve enfisema de partes blandas en pared torácica derecha.

Impresión:
Colección líquida del lóbulo superior derecho, posiblemente residual de la lesión quística inicial - postquirúrgica. Hidroneumotórax derecho leve. Atelectasia de lóbulos inferiores.